TC de tórax
Descripción de hallazgos: Árbol traqueo bronquial principal permeable. Artefacto por movimiento respiratorio. No se observa imágenes de condensación. Nódulo de 6 mm en segmento anterior del lóbulo superior derecho (imagen 120). Atelectasia basal derecha. Leve derrame pleural bilateral, mayor a derecha. No se observa derrame pericárdico. Corazón levemente aumentado de tamaño. Tronco de la arteria pulmonar de calibre normal. Resto de grandes vasos mediastínicos de trayecto y calibre normal. No se observa linfonodos mediastínicos mayores de 10 mm. Esqueleto torácico sin lesiones traumáticas ni infiltrativas.
Impresión diagnóstica: Leve derrame pleural bilateral, mayor a derecha. Cardiomegalia leve. Nódulo pulmonar derecho, de naturaleza indeterminada.